Informe de TC de tórax
Hallazgos: En comparación con estudio previo se aprecia resolución completa del vidrio esmerilado bilateral. No se observan focos de condensación ni nódulos. Línea parenquimatosa y escasas opacidades irregulares en lóbulo superior derecho, seguramente residuales. Discreta estenosis del bronquio lobar superior derecho, sin cambios. No se observa derrame pleural. No se observan adenopatías mediastínicas. Linfonodos cervicales inferiores derechos sin cambios. Catéter venoso yugular izquierdo y sonda enteral sin cambios. Resto del examen sin variaciones significativas que consignar.
Impresión: Escasas opacidades de aspecto residual en lóbulo superior derecho.